TC de tórax

Hallazgos:
Árbol traqueo-bronquial principal permeable. Pequeños nódulos pulmonares bilaterales sin cambios al comparar con estudio anterior. A derecha, el mayor de ellos mide 6 mm (imagen 217) y izquierda también mide 6 mm, se ubica en el lóbulo inferior izquierdo (imagen 103). No han aparecido nuevos nódulos. Nódulo calcificado de 4 mm en el segmento ápico posterior del lóbulo superior izquierdo. Quiste pulmonar de 8 mm en el segmento basal medial del lóbulo inferior derecho. Tenues áreas de atenuación en vidrio esmerilado periféricos de predominio en lóbulo inferior izquierdo y língula. Superficies pleurales y pericardio sin alteraciones. Corazón de tamaño normal. Calcificaciones coronarias izquierdas. Grandes vasos mediastínicos de trayecto y calibre normales. Ateromatosis cálcica aórtica y de vasos supra aórticos. No se observan linfonodos mediastínicos aumentados de tamaño. Nódulo de mama izquierda de menor tamaño que en el estudio anterior, medía 27 mm actualmente mide 23 mm, sin embargo se observan ganglios axilares aumentados de tamaño, de hasta 14 mm. Esqueleto torácico se observan pequeñas imágenes líticas en cuerpos vertebrales y esternales. No se observan lesiones destructivas. Pequeño lipoma intramuscular dorsal derecho de 3, 3 x 1,6 cm.

Impresión:
Nódulos pulmonares bilaterales, de naturaleza indeterminada, sin cambios al comparar con estudio previo. Atenuación en vidrio esmerilado de predominio en lóbulo inferior izquierdo que impresiona en contexto inflamatorio. Nódulo de mama izquierda de menor tamaño. Adenopatías axilares izquierdas. Pequeñas lesiones óseas líticas.